TC de tórax
Hallazgos: Tráquea y bronquios principales permeables. Persisten sin variaciones significativas las fracturas costales derechas (4 -12°) e izquierdas (2°- 12° ), con signos de consolidación, a izquierda asociadas a secuelas parenquimatosas antes descritas, también sin cambios. Se mantienen las atelectasias subsegmentarias de lóbulo medio, língula y lóbulo inferior izquierdo. No se observa derrame pleural, focos de condensación ni nódulos pulmonares sospechosos. Pericardio sin alteraciones. Corazón de tamaño normal. Calcificaciones coronarias. Grandes vasos mediastínicos de trayecto y calibre normal. Calcificación parietal de la aorta y vasos supraaórticos. No se observa linfonodos mediastínicos aumentados de tamaño. Acuñamiento de cuerpos vertebrales T11 y L1. En las porciones visibles del abdomen persiste la dilatación aneurismática de la aorta abdominal infrarrenal de 50 mm. Vesícula biliar con cálculo de 23 mm. Riñón izquierdo disminuido de tamaño.
Impresión: Examen sin cambios significativos.